Informe de TC de tórax

Descripción de hallazgos:
Vía aérea principal permeable. Tenue opacidad en vidrio esmerilado peribroncovascular en el segmento anterior del lóbulo superior derecho. Nódulo de 3 mm en segmento apical del lóbulo superior derecho. Imágenes micronodulares centrolobulillares de predominio periférico en los lóbulos superiores. No se observa derrame pleural ni neumotórax. Grandes vasos mediastínicos de trayecto y calibre normales. Corazón de tamaño normal. No se observa derrame pericárdico. Linfonodos cervicales inferiores izquierdos, paratraqueales superiores e inferiores derechos, prevasculares y subaórticos de hasta 11 mm. Linfonodo paracardíaco derecho de 4 mm. Linfonodos hiliares bilaterales aumentados de tamaño hasta 15 mm a derecha.

Impresión:
Adenopatías hiliares bilaterales, cervicales inferiores izquierdas y algunas mediastínicas. Pequeño foco de vidrio esmerilado en el lóbulo superior derecho, inespecífico, pudiera ser de origen inflamatorio.